INFORME DE TC DE TÓRAX
HALLAZGOS: Examen técnicamente adecuado, con buena opacificación de la arteria pulmonar y sus ramas. Artefacto de movimiento respiratorio, lo que limita la interpretación del examen. No se observan defectos de llene en el árbol arterial pulmonar compatibles con trombos. Tronco de la arteria pulmonar de 26 mm de diámetro. Cámaras cardiacas de tamaño conservado, con relación VD/VI < 1. Calcificaciones coronarias. Superficie pericárdica sin alteraciones. Aorta de calibre conservado, con leve ateromatosis y de troncos supraaórticos. No se observan linfonodos mediastínicos aumentados de tamaño. Árbol traqueo-bronquial principal permeable. Contenido endoluminal del bronquio inferior izquierdo, asociado a atelectasia completa del lóbulo pulmonar respectivo. No se identifican imágenes de condensación ni nódulos sospechosos. Derrame pleural masivo a derecha, sin signos de loculación, asociado a atelectasia completa del pulmón. Mínimo derrame pleural izquierdo. Esqueleto torácico sin lesiones. Signos de daño hepático.
IMPRESIÓN: Examen sin evidencias de tromboembolismo pulmonar. Derrame pleural masivo a derecha, sin signos de loculación. Mínimo derrame pleural izquierdo. Obstrucción del bronquio inferior izquierdo, con atelectasia completa del lóbulo inferior. Ateromatosis coronaria y aórtica. Signos de daño hepático crónico.